Descripción de hallazgos:
Vía aérea principal permeable. Pequeño foco de condensación y atelectasia en segmento medial de lóbulo medio. Opacidad nodular poco definida rodeado de un halo en vidrio esmerilado en el segmento apicoposterior del lóbulo superior izquierdo. Engrosamiento septal y del intersticio axial pulmonar bilateral. Patrón en mosaico pulmonar bilateral, más acentuado a izquierda. Leve derrame pleural bilateral, mayor a derecha. No se observa neumotórax. Grandes vasos mediastínicos de trayecto y calibre normales, con algunas placas de ateroma parietales aórticas. No se observan imágenes sugerentes de tromboembolismo pulmonar. Aumento de calibre de vena cava inferior y venas suprahepáticas. Corazón globalmente aumentado de tamaño, con marcado crecimiento de las aurículas. Imagen nodular endoluminal en la aurícula izquierda compatible con trombo, que mide aproximadamente 60 x 52 mm. Leve derrame pericárdico. Linfonodos mediastínicos de tamaño normal, algunos de ellos calcificados. Calcificaciones gruesas en glándula suprarrenal derecha.

Impresión:
Cardiomegalia con trombo intracavitario en aurícula izquierda. Signos de edema pulmonar. Leve derrame pleural bilateral mayor a derecha y leve derrame pericárdico. Condensación y atelectasia parcial del lóbulo medio. Opacidad focal en lóbulo superior izquierdo, inespecífica. Ateromatosis cálcica aórtica. /addendum 12-Aug-13 Addendum creado por [NOMBRE] Addendum: No es posible descartar que la masa auricular izquierda corresponda a mixoma. De estimarse necesario, puede ser de utilidad complementar estudio con RM.